TC de tórax
Hallazgos: Vía aérea principal permeable. Discreto engrosamiento difuso de las paredes bronquiales. No se observa focos de condensación, nódulos pulmonares de carácter sospechoso ni signos de enfermedad intersticial. Quiste aéreo de pared fina de 8 mm subpleural en el segmento apical del lóbulo superior derecho, inespecífico. Bandas atelectásicas en língula y lóbulo medio. Superficie pleural lisa, sin derrame. Grandes vasos mediastínicos de calibre normal, el tronco arteria pulmonar mide 24 mm. Corazón de tamaño normal, pericardio fino, sin derrame. No se observaron adenopatías ni lesiones óseas de carácter agresivo o traumático. Disminución difusa de la densidad hepática.
Impresión diagnóstica: Esteatosis hepática.